Descripción de hallazgos: Árbol traqueo-bronquial principal permeable. Pulmones adecuadamente insuflados, sin imágenes de condensación. Se observan tres nódulos pulmonares derechos de 2 mm en el segmento superior del lóbulo inferior (imagen 153), menor a 2 mm en el segmento posterior del lóbulo superior (imagen 142) y de 4 mm en el segmento basal lateral del lóbulo inferior (imagen 181). Los dos primeros están relacionados con la cisura y posiblemente corresponden a linfonodos. Se identifican dos nódulos pulmonares izquierdos de 3 mm en la língula (imagen 113) y de 4 mm en el segmento basal lateral del lóbulo inferior izquierdo (imagen 160) Nódulos pulmonares calcificados, benignos. No se identifica derrame pleural. Corazón de tamaño normal. Pericardio sin alteraciones. Grandes vasos mediastínicos de trayecto y calibre normales. Ateromatosis aórtica. Algunos linfonodos mediastínicos calcificados. Secuelas de fractura del noveno al onceavo arco costal posterior derecho. Cambios degenerativos de la columna dorsal.
Impresión: Pequeños nódulos pulmonares de naturaleza indeterminada. Ateromatosis aórtica.